Descripción de hallazgos: Examen técnicamente adecuado, con buena opacificación de la arteria pulmonar y sus ramas. No se observan defectos de llene en el árbol arterial pulmonar compatibles con trombos. Tronco de la arteria pulmonar de 26 mm de diámetro. Cámaras cardiacas de tamaño conservado, con relación VD/VI < 1. Grandes vasos mediastínicos sin alteraciones. No se observan linfonodos mediastínicos aumentados de tamaño. Superficies pleurales y pericardio sin alteraciones. Árbol traqueo-bronquial principal permeable. Opacidades nodulares centrolobulillares en vidrio esmerilado que comprometen ambos campos pulmonares, algunas de ellas con patrón de "árbol en brote", más confluentes en lóbulo medio y los segmento basal lateral del LID y posterior del LSD. Hernia de Bochdalech a izquierda. Esqueleto torácico sin lesiones traumáticas ni infiltrativas evidentes.
Impresión: Examen sin evidencias de tromboembolismo pulmonar. Los hallazgos descritos en el parénquima pulmonar son compatibles con una bronquiolitis infecciosa.